TC de tórax
Descripción de hallazgos: Vía aérea principal permeable. No se observa focos de condensación ni nódulos pulmonares. No se observa derrame pleural. Superficie pleural lisa. Grandes vasos mediastínicos permeables y de calibre normal. Corazón de tamaño conservado. No se observa derrame pericárdico. No se identifica adenopatías. Esqueleto torácico sin lesiones destructivas.
Impresión diagnóstica: Sin evidencias de diseminación secundaria.